ANTECEDENTES CLÍNICOS:
Neoplasia tiroidea operada. Nódulo pulmonar.

DESCRIPCIÓN DE HALLAZGOS:
Tráquea y bronquios permeables. No se observan focos de condensación o nódulos sospechosos. Pequeño nódulo subpleural adyacente a la cisura mayor izquierda, sin cambios. Superficies pleurales normales. Aorta torácica y arteria pulmonar de calibre conservado. Corazón de tamaño normal. Linfonodos hiliares y mediastínicos normales. Leve hiperplasia del timo. Linfonodos cervicales inferiores derechos de tamaño dentro límites normales, miden menos de 10 mm en este control. Estructura ósea sin lesiones.

IMPRESIÓN:
Pequeño nódulo izquierdo sin cambios. Linfonodos cervicales inferiores de leve menor tamaño que en estudio anterior. Hiperplasia del timo.